Hallazgos: Árbol tráqueo-bronquial principal permeable. Grandes vasos mediastínicos de trayecto y calibre normales. Nódulos pulmonares sólidos, uno de 5 mm, sólido, en el segmento basal posterior del lóbulo inferior derecho (imagen 185) y otros de 2-3 mm en el segmento basal posterior del lóbulo inferior derecho (imagen 192), en el segmento basal posterior del lóbulo inferior izquierdo (imagen 239) y en el segmento lateral del LM (imagen 129). No se observa derrame pleural ni pericárdico. No se identifica adenopatías mediastínicas. Corazón de tamaño normal. No se observa lesiones óseas torácicas destructivas. Masa hepática hipodensa en la región central, de aproximadamente 8 cm, concordante con diagnóstico de referencia.
Impresión diagnóstica: Nódulos pulmonares bilaterales, de naturaleza indeterminada.